ANTECEDENTES CLÍNICOS:
Neoplasia de colon. Se compara con tomografía del 25 de junio de 2018.

DESCRIPCIÓN DE HALLAZGOS:
Tráquea y bronquios permeables. No se observan focos de condensación o nódulos sospechosos. Opacidad lineal de aspecto residual en el lóbulo inferior izquierdo sin cambios. Se ha desarrollado un derrame pleural derecho leve a moderado, sin signos de loculación. Catéter venoso en el tronco braquiocefálico izquierdo. Disminución de calibre del tronco venoso braquiocefálico izquierdo con aspecto de secuela de trombosis previa. Aorta torácica y arteria pulmonar de calibre conservado. Corazón de tamaño normal. Se observan adenopatías mediastínicas, la de mayor tamaño subcarinal de hasta 19 mm. Adenopatías hiliares derechas normales, de hasta 10 mm que no estaban presentes previamente. Adenopatía periesofágica de leve mayor tamaño, medía 11 mm, mide 15 mm en este control. Linfonodos cervicales inferiores y axilares normales. Estructura ósea sin lesiones destructivas o infiltrativas.

IMPRESIÓN DIAGNÓSTICA:
Aparición de derrame pleural derecho. Adenopatías hiliares y mediastínicas que no estaban presentes previamente. Leve aumento de tamaño de adenopatía periesofágica.